Informe de TC de tórax
Hallazgos: Masa mediastínica de 8,6 x 11,4 x 12,5 cms, de bordes bien definidos, con densidad de partes blandas heterogénea, con areas vascularizadas, y finas estructuras vasculares en su interior. Contacta el pericardio, desplazada a la pared lateral del VI, y la vena pulmonar superior izquierda, y ocupa gran parte del hemitórax izquierdo. De su aspecto más craneal hay una imagen de clip quirúrgico. No se obsrevan linfonodos aumentados de tamaño. Árbol traqueobronquial principal permeable. No se observan imágenes de condensación ni nódulos sospechosos. Atelectasias compresivas prácticamente completas de la língula y lóbulo inferior izquierdo. Banda parenquimatosa retráctil asociada a bronquiectasias por tracción aislada en segmento apicoposterior de LSI. Superficies pleurales y pericardio sin alteraciones. Corazón de tamaño normal. Grandes vasos mediastínicos de calibre y trayecto normales, permeables. Prominencia de arterias bronquiales hasta 2.5 mm. Reservorio subcutáneo en pared torácica superior derecha, catéter con extremo distal en ventrículo derecho. Enfisema en las partes blandas en torno al reservorio.
Impresión: Masa mediastínica de gran tamaño, que de acuerdo con antecedente corresponde a recidiva , eventualmente sería mejor caracterizada con RM. Atelectasia de la língula y del lóbulo inferior izquierdo.